Tomografía computada de tórax
Descripción de hallazgos: Árbol traqueo-bronquial principal permeable. No se observa imágenes de condensación ni nódulos sospechosos. Pequeño nódulo sólido poligonal basal posterior izquierdo de 3 mm (imagen 234), que puede corresponder a un linfonodo intrapulmonar, sin cambios en tamaño. Pequeño nódulo calcificado de 2 mm en segmento apical del lóbulo superior derecho, benigno. Trazas de enfisema centrolobulillar. Bandas atelectásicas basales izquierdas. Se ha resuelto el derrame pleural izquierdo. No derrame pleural derecho ni pericárdico. Cardiomegalia global. Calcificaciones en vasos coronarios. Prótesis mitral y cambios postquirúrgicos de revascularización miocárdica. Alambres metálicos esternales continuos. Grandes vasos mediastínicos de trayecto y calibre normales. El tronco de la arteria pulmonar mide 29 mm. Placas de ateroma parcialmente calcificadas en el arco aórtico y aorta descendente. No se observa adenopatías mediastínicas, hiliares ni axilares. Nódulos tiroideos bilaterales sin cambios. Pequeña hernia hiatal, con imagen en tercio distal esofágico sugerente de un pequeño divertículo. Marcapasos bicameral en la región pectoral izquierda, con electrodos con extremos distales en orejuela y ventrículo derechos. Esqueleto torácico sin lesiones traumáticas ni infiltrativas evidentes. Cambios degenerativos multisegmentarios de la columna dorsal.
Impresión: Estudio sin evidencia de diseminación torácica de primario conocido. Resolución del derrame pleural izquierdo. Mínimo enfisema pulmonar. Cardiomegalia. Enfermedad ateromatosa aórtica y de vasos coronarios. Hernia hiatal. Resto del estudio sin cambios significativos.